TC de tórax
Hallazgos: Traquea y bronquios fuentes permeables. Persiste el engrosamiento bilateral de las paredes bronquiales con algunas bronquiectasias cilíndricas en la língula y lóbulo superior izquierdo. Persisten las adenomatías mediastínicas paratraqueales inferiores y subcarinales con calcificaciones puntiformes, así como las adenopatías hiliares bilaterales, que también muestran algunas calcificaciones, determinando estenosis bronquial mayor hacia el lóbulo medio e inferior izquierdo, sin cambios respecto a estudio previo. Campos pulmonares con algunos nódulos, el de mayor tamaño de 4 mm. en el segmento superior del lóbulo inferior izquierdo, sin cambios. No se observan focos de condensación. Derrame pleural laminar bilateral, no presente en examen previo. Atelectasias subsegmentarias bibasales y en lóbulo medio. Mínimo enfisema centrolobulillar bilateral. Aumento de calibre del tronco de la arteria pulmonar, mide aproximadamente 35 mm y dilatación de aorta ascendente, sin cambios. Corazón de tamaño conservado. Persiste una leve cantidad de líquido pericárdico. Nódulos tiroideos hipodensos en el istmo y el lóbulo derecho de 13 y 7.5mm respectivamente. Pequeño quiste en el segmento hepático II.
Impresión: Control de mediastinitis e hileítis fibrosante, con aparición de derrame pleural laminar bilateral. Nódulos tiroideos. Resto del examen sin cambios respecto a estudio previo. .